Hallazgos: Vía aérea principal permeable. Opacidades en vidrio esmerilado y focos de condensación, algunos de ellos de morfología redondeada, que comprometen todos los lóbulos pulmonares y se distribuyen predominantemente hacia la periferia. No se identifica derrame pleural. Grandes vasos mediastínicos de trayecto y calibre normal. Corazón de tamaño normal, no se observa derrame pericárdico. No se observan linfonodos mediastínicos mayores a 10 mm. Estructura ósea sin lesiones de aspecto agresivo.
Impresión: Hallazgos altamente sospechosos de neumonía por COVID 19.